ANTECEDENTES : Control de nódulos pulmonares. Se dispone de tomografía computada previa del 15 de mayo del presente año para comparar. HALLAGOS: Tráquea y bronquios principales permeables, signos de lobectomía inferior izquierda, sin evidencias de proliferación en torno al muñón. En el segmento ápico posterior del lóbulo superior izquierdo persiste un nódulo de 6 mm. en vidrio esmerilado (imagen 72). Nódulo sólido en el segmento superior del lóbulo inferior izquierdo de 5 mm. (imagen 103). Nódulo en vidrio esmerilado en este mismo segmento, de aproximadamente 4 mm. (imagen 117). No se agregado nuevos nódulos pulmonares. Persiste nódulo calcificado del lóbulo superior derecho sin variación. Mediastino sin adenopatías. Aorta y arteria pulmonar de calibre normales.

IMPRESIÓN DIAGNÓSTICA:
Control de nódulos pulmonares, que han permanecido estables, no se han agregado nuevos nódulos .